TOMOGRAFÍA COMPUTADA DE TÓRAX
HALLAZGOS: Árbol traqueo-bronquial principal permeable. Pulmones adecuadamente insuflados, sin imágenes de condensación. Nódulos pulmonares: · De 2 mm en el segmento apical del LSD y subpleural de 4 mm en el segmento anterior del LSD. · Calcificado de 3 mm en el segmento posterior del LSD · De 3 mm en el segmento medial del lóbulo medio y subpleural de 6 mm en el segmento lateral del lóbulo medio. · 3 nódulos de 4 mm en el segmento basal lateral del LII, uno subpleural. No se observa derrame pleural. Corazón de tamaño normal. No se observa derrame pericárdico. Grandes vasos mediastínicos de trayecto y calibre normales. Linfonodos hiliares izquierdos de hasta 10 mm. Nódulo tiroideo izquierdo de 20 mm. Esqueleto torácico sin alteraciones significativas.
IMPRESIÓN: Nódulos pulmonares de naturaleza indeterminada. Pequeño granuloma calcificado en el segmento posterior del LSD. Nódulo tiroideo izquierdo.